TC DE TÓRAX

HALLAZGOS:
Árbol traqueo-bronquial principal permeable. No se identifica focos de condensación ni nódulos de carácter sospechoso. Superficies pleurales y pericardio sin alteraciones. Corazón de tamaño normal. Grandes vasos mediastínicos de calibre y trayecto normales. Tejido tímico en el espacio prevascular sin cambios, posiblemente hiperplasia. Persiste adenopatía paraesofágica izquierda, de similar tamaño en comparación con estudio previo, mide 15 mm de eje menor. No han aparecido nuevas adenopatías mediastínicas. Esqueleto torácico sin lesiones traumáticas ni infiltrativas evidentes.

IMPRESIÓN:
Adenopatía paraesofágica izquierda, sin cambios.